Informe de TC de tórax

Descripción de hallazgos:
Tráquea y bronquios principales permeables. No se identifican imágenes de condensación. Pequeñas opacidades nodulares de morfología triangular y que miden entre 2 y 3 mm, en lóbulo superior derecho (imágenes 66 y 123) y en segmento anterior del lóbulo superior izquierdo (imagen 128), con el aspecto de linfonodos intrapulmonares. Pequeño nódulo sólido subpleural de 4 mm en el lóbulo superior izquierdo (imagen 75). Grandes vasos mediastínicos de calibre y trayecto conservados. Superficies pleurales y pericardio sin alteraciones. Corazón de tamaño normal. No se observan adenopatías mediastínicas mayores de 10 mm. Esqueleto torácico sin lesiones destructivas evidentes.

Impresión:
Pequeño nódulo izquierdo, indeterminado.